Hallazgos:
Árbol traqueobronquial principal permeable. Engrosamiento parietal difuso bronquial bilateral, mayor a derecha. Bronquiectasias y bronquielectasias en los segmentos apical y anterior del LSD asociadas a engrosamiento septal, tenue vidrio esmerilado y disminución de volumen. También se aprecian otras bronquiectasias en el segmento medial del lóbulo medio. Imagen quística aérea de morfología irregular y de pared algo engrosada, localizada adyacente al aspecto postero lateral derecho de la tráquea y que mide de 30 x 55 m. Pequeño trayecto que impresiona comunicado al lumen traqueal (imagen 66 serie 2 e imagen 33 serie 3). No se observan focos de condensación. Dos nódulos sólidos de 6mm, en el segmento basal anterior del LID (imagen 186) y en otro en el basal lateral del LII (imagen 197), de 6mm. Los restantes nódulos sólidos miden entre 2 y 4mm, por ejemplo en lóbulo superior derecho (imagen 79 y 108), en lóbulo medio (imagen 135) y LII (imágenes 129 y 251). Superficies pleurales y pericardio sin alteraciones. No se aprecia derrame pleural ni pericárdico. Corazón de tamaño normal. Calcificaciones en el plano valvular aórtico. Grandes vasos mediastínicos de calibre normal. Adenopatías paratraqueal inferior derecha y otra subaórtica de hasta 11 mm. Pequeñas adenopatías en la cadena mamaria interna izquierda de 4 mm. No se observan lesiones de aspecto agresivo evidentes en esqueleto torácico. Se visualiza parcialmente la masa en el espacio carotídeo izquierdo, que puede corresponder a un conglomerado adenopático.

Impresión:
Nódulos sólidos de naturaleza indeterminada. Adenopatías partraqueal derecha y subaórtica, en cadena mamaria interna y cervicales izquierdas. Lesión quística aérea paratraqueal derecha, que puede corresponder a un traqueocele con contenido. Bronquiectasias y bronquielectasias del LSD y LM. Calcificaciones en el plano valvular aórtico.